TC DE TÓRAX

Antecedentes clínicos de la cérvico-uterino en control. No se dispone exámenes previos para comparar. Paciente refiere mieloma múltiple. Hallazgos. Tráquea y bronquios principales calibre normal, permeables. Examen limitado por importantes artefactos respiratorios. Leve engrosamiento intersticial periférico subpleural, determinado por fenómenos de congestión pulmonar. Derrame pleural bilateral, con espesores de 35 mm a izquierda. Atelectasia subsegmentaria en segmentos basales de ambos lóbulos inferiores, lóbulo medio y língula inferior. No se identifican áreas de condensación ni lesiones nodulares pulmonares categóricas. Corazón de tamaño normal. Arteria pulmonar calibre conservado. Ateromatosis y elongación aórtica. Vena cava superior permeables. Tronco vasculares supraaórticos sin alteraciones. Arteria subclavia derecha aberrante como trayecto retro esofágico como variante la normalidad. No se identifican adenopatías mediastínicas ni axilares. Múltiples lesiones líticas con masa de partes blandas en esternón, en múltiples arcos costales bilaterales, ambas escápulas y en la columna dorsolumbar, que comprometen cuerpos vertebrales y arcos posteriores. Fracturas en cuerpos vertebrales en T7 y T10, con moderada pérdida de altura.

IMPRESIÓN:
Múltiples lesiones óseas en tórax de carácter secundario. Determinan fractura de cuerpos vertebrales de T7 y T10. Hallazgos compatibles con fenómenos de congestión pulmonar. Derrame pleural bilateral. Atelectasias subsegmentarias bibasales.